Tomografía computada de tórax
Antecedentes clínicos: CA renal operado en agosto de 2015. Metástasis pulmonares. Hipercalcemia en estudio. Obs síndrome paraneoplásico.
Hallazgos: Los nódulos pulmonares visualizados previamente han aumentado de tamaño y se han hecho evidente otros nódulos. A derecha los de mayor miden 12 mm (imagen 149 y 219). En el lado izquierdo se observa una lesión nodular en relación a la cisura mayor izquierda que no era evidente previamente que mide 16 mm en el eje mayor. (Imagen 319). Disminución de volumen en ambos lóbulos inferiores. Aumento atenuación en vidrio esmerilado en el lóbulo inferior izquierdo y atelectasia con condensación en el segmento basal posterior del lóbulo inferior derecho. No se observa derrame pleural. Aorta torácica y arteria pulmonar de calibre conservado. Aterosclerosis aórtica y coronaria. Corazón de tamaño normal. Leve derrame pericárdico sin cambios. No se observan adenopatías hiliares o mediastínicas. Linfonodos cervicales inferiores y axilares normales. No se observan lesiones óseas destructivas.
Impresión: Nódulos pulmonares bilaterales compatibles con metástasis que han aumentado de tamaño comparar con estudio anterior. Atelectasia del segmento basal posterior del lóbulo inferior derecho. Opacidad en vidrio esmerilado en el lóbulo inferior izquierdo que puede corresponder a un compromiso inflamatorio. Aterosclerosis aórtica y coronaria.